TC de tórax
Descripción de hallazgos: Tráquea y bronquios principales permeables. Pulmones poco insuflados, tenue opacidad en las bases de aspecto hipoventilatorio. No observo foco de condensación. Timo de tamaño normal para la edad. Corazón y vasos del mediastino de calibre y trayecto conservados. No se demostró adenopatías mediastínicas o hiliares. No hay derrames pleural, ni pericárdico. No hay evidencia de lesiones óseas destructivas.
Impresión: Sin hallazgos de significado patológico específico.